TC de tórax
Hallazgos: Examen técnicamente limitado por artefacto de movimiento. Árbol tráqueo-bronquial principal permeable. Leve engrosamiento de las paredes bronquiales más evidente en lóbulos inferiores, inespecífico. Atelectasias parciales de ambos lóbulos inferiores. Derrame pleural bilateral de leve cuantía. No se observa linfonodos mediastínicos aumentados de tamaño. Linfonodo supraclavicular derecho aumentado de tamaño, mide 16mm. Corazón de tamaño normal. Calcificaciones del anillo valvular aórtico. Calcificaciones en arterias coronarias. Derrame pericárdico de leve cuantía. Aorta de trayecto y calibre conservados. Placas de ateroma con calcificaciones en aorta y vasos arteriales supraaórticos. Resto de grandes vasos mediastínicos de calibre conservado. Catéter subclavio derecho cuyo extremo distal impresiona encontrarse por fuera de la pared de la vena yugular interna ipsilateral, la que presenta un trombo luminal que se extiende en sentido cefálico. El tejido adiposo adyacente, a nivel del mediastino superior, se muestra aumentado de densidad, e impresiona desplazar al lóbulo tiroideo derecho hacia contralateral y posterior. La tráquea se encuentra desplazada hacia la izquierda. Aumento de densidad del plano subcutáneo de la base del cuello, de la pared anterior del aspecto superior del tórax y de la región axilar, a derecha.No se identifica colecciones.
Impresión: El aumento de la densidad del tejido adiposo es sugerente de edema - infiltración hemática con desplazamiento de la tráquea y tiroides hacia contralateral, en relación a la presencia de catéter venoso central derecho cuyo extremo distal impresiona encontrarse a nivel extraluminal.Trombosis de la vena yugular interna derecha. Adenopatía supraclavicular derecha. Ateromatosis cálcica de la aorta, arterias coronarias y vasos arteriales supraaórticos. Calcificaciones del anillo valvular aórtico. Derrame pleural y pericárdico de leve cuantía. Atelectasias parciales de ambos lóbulos inferiores.